TC DE TÓRAX
DESCRIPCIÓN DE HALLAZGOS: Árbol traqueo bronquial principal permeable. No se observa focos de condensación ni nódulos sospechosos. Superficies pleurales y pericárdicas sin alteraciones. Grandes vasos mediastínicos de trayecto y calibre normal. Corazón de tamaño normal. No se observa linfonodos mediastínicos ni hiliares mayores a 10 mm. No se observan lesiones óseas destructivas. Espondilosis dorsal.
IMPRESIÓN DIAGNÓSTICA: Examen sin evidencias de compromiso secundario de primario conocido.